TC de tórax

Hallazgos:
Árbol traqueo-bronquial principal permeable. Pulmones adecuadamente insuflados, sin imágenes de condensación. Imagen lineal de aspecto cicatricial en lóbulo superior derecho. No se observa nódulos pulmonares sospechosos. Superficies pleurales y pericardio sin alteraciones. Corazón de tamaño aumentado, con predominio de la aurícula izquierda. Grandes vasos mediastínicos de trayecto y calibre normales. Tronco de la arteria pulmonar mide 27 mm. Ateromatosis calcificada de arco aórtico, troncos supraaórticos y arterias coronarias. No se observa placas calcificadas en la aorta ascendente, sólo escasas calcificaciones en los senos de Valsalva. No se observa linfonodos mediastínicos mayores de 10 mm. Linfonodo calcificado paratraqueal inferior derecho. Esqueleto torácico sin lesiones traumáticas ni infiltrativas evidentes.

Impresión diagnóstica:
Cardiomegalia. Ateromatosis aórtica, de troncos supraaórticos y arterias coronarias.